Hallazgos:
Espacio post neumonectomía sin variaciones. Tráquea y bronquios principales izquierdos permeables. Grandes vasos mediastínicos de calibre normal. Calcificaciones parietales en arco aórtico. Pequeños nodulos pulmonares calcificados en el segmento apicoposterior del lobulo superior izquierdo, asociados a dilatación cilíndrica de estructuras bronquiales adyacentes. En el segmento lingular se aprecia leve dilatación bronquial y algunos nódulos centrolobulillares con morfología de árbol en brote compatibles con impactación mucosa de la vía aérea pequeña. No hay derrame pleural. Corazón de tamaño conservado. No se observan linfonodos mediastínicos aumentados de tamaño. Cambios post quirúrgicos en la parrilla costal derecha.

Impresión diagnóstica:
Neumonectomía derecha. Escasas bronquiectasias e impactación mucosa de la via aerea pequeña en el lobulo superior izquierdo.